Tomografía computada de tórax
Descripción de hallazgos: Árbol tráqueo-bronquial principal permeable. Grandes vasos mediastínicos de calibre normal. Arteria carótida común izquierda emerge de tronco arterioso braquiocefalico derecho (variante anatómica). Calcificación del ligamento arterioso. Pulmones bien insuflados, sin imágenes de condensación. Nódulo pulmonar sólido de 6 mm en el segmento superior del lóbulo inferior derecho. No se observa derrame pleural. No se observa linfonodos mediastínicos aumentados de tamaño. Corazón de tamaño normal.
Impresión: Pequeño nódulo pulmonar de naturaleza indeterminada.